Tomografía computada de tórax
Hallazgos: Árbol traqueo-bronquial principal permeable. Cambios cicatriciales apicales bilaterales. No se observan focos de condensación. Se observa un nódulo sólido de 12 mm, de contornos irregulares (imagen 76) y un nódulo en vidrio esmerilado de 5 mm (imagen 63) en el segmento apical del lóbulo superior derecho. Leve enfisema paraseptal y centroacinar en lóbulos superiores. Superficies pleurales y pericardio sin alteraciones. Corazón de tamaño normal. Grandes vasos mediastínicos de trayecto y calibre normales. No se observan linfonodos mediastínicos aumentados de tamaño. En aorta descendente torácica distal se observa placa de ateroma hipodensa con escasas calcificaciones. Placas de ateroma calcificadas en aorta y coronarias. Esqueleto torácico sin lesiones traumáticas ni infiltrativas evidentes.
Impresión: Nódulo pulmonar superior derecho de naturaleza indeterminada. Podría corresponder a una lesión neoplásica o eventualmente inflamatoria. Pequeño nódulo subsólido apical derecho inespecífico. Leve enfisema pulmonar. Ateromatosis cálcica aórtica y coronaria. Se sugiere controlar en 4 semanas.